Hallazgos: Árbol traqueo-bronquial principal permeable. No se identifica focos de condensación ni nódulos pulmonares. Superficies pleurales y pericardio sin alteraciones. Corazón de tamaño normal. Grandes vasos mediastínicos de trayecto y calibre normal. Ateromatosis aórtica y coronaria. No se identifican linfonodos mediastínicos mayores de 10 mm. No se observan lesiones óseas de aspecto sospechoso.
Impresión: Estudio sin evidencia de diseminación tóracica. Ateromatosis aórtica y coronaria.